HALLAZGOS:
En el segmento proximal de la tráquea se observa una lesión nodular de aproximadamente 1,7 cm de diámetro que infiltra la pared posterior, dejando un lumen de aproximadamente 7 mm en la zona de menor calibre. Presenta contiguidad con la masa remanente de tejido tiroideo paratraqueal izquierdo. Han aparecido numerosos nódulos pulmonares. Los de mayor tamaño alcanzan aproximadamente 15 mm de diámetro. La masa del segmento basal medial del lóbulo inferior derecho ha desaparecido, observándose algunos clips metálicos y una lesión nodular de aproximadamente 1 cm a ese nivel, Engrosamiento paravertebral derecho a la altura de D4, de aproximadamente 13 mm. Ha aparecido un nodulo de 2 cm en la pared toracica derecha, a la altura del vértice de la escápula. No se observan linfonodos mediastínicos aumentados de tamaño.

IMPRESIÓN DIAGNÓSTICA:
Nodulos pulmonares y nódulo de la pared toracica, compatibles con metástasis . Invasión local de la tráquea proximal.